Descripción de hallazgos:
Se logra adecuado contraste a nivel de arteria pulmonar y ramas segmentarias. Se observa defecto de llene en la arteria segmentaria basal lateral del lóbulo inferior izquierdo, sugerente de trombo, con repermeablizaci{on hacia distal. Arteria pulmonar a nivel de la bifurcación de calibre normal. Cámaras cardiacas de tamaño normal, sin desviación de septo y con relación VD/VI menor a 1. Árbol tráqueo-bronquial principal permeable. Grandes vasos mediastínicos de trayecto normal. Aorta ascendente mide 43 mm. en su eje mayor. La porción sinusal mide 44 mm. Aorta descendente mide 26 mm en su eje mayor. Pulmones regularmente insuflados, sin imágenes de condensación. Atelectasia subsegmentaria basal derecha y pequeña atelectasia apical izquierda, de aspecto cicatricial. No se observa derrame pleural. No se observa linfonodos mediastínicos aumentados de tamaño. Linfonodo hiliar derecho calcificado, de 1 cm. Pequeña hernia posterolateral derecha, con contenido adiposo.

Impresión diagnóstica:
Tromboembolismo pulmonar de la arteria segmentaria basal lateral del lóbulo inferior izquierdo sin signos de sobrecarga ventricular derecha. Dilatación de la aorta ascendente que incluye la raíz aórtica. Pequeña hernia posterolateral derecha